TC de tórax
Hallazgos: Árbol traqueo bronquial principal permeable. Atelectasia subsegmentarias bilaterales, mayores en ambos lóbulos inferiores. Se ha resuelto el neumotórax izquierdo y neumomediastino presentes en el examen previo. Material metálico de sutura en relación a los segmentos basal posterior y lateral del lóbulo inferior izquierdo. No se observan focos de condensación. Múltiples lesiones nodulares pulmonares bilaterales de menor cuantía que en examen previo, la mayoría de menor tamaño y algunas estables, las mayores de ellas en el segmento inferior de la língula de 17 mm, anterior del lóbulo superior derecho de 12 mm y basal posterior del lóbulo inferior derecho de 17 mm. Cambios postquirúrgicos de pleurodesis bilateral. Lesión de aspecto quístico en el ápice pulmonar izquierdo, mide hasta 42 mm de diámetro mayor, que en estudios previos correspondia a una cavidad de contenido aereo. La lesion perihiliar izquierda presenta casi nulo realce, y menor tamaño que en estudio previo (47 vs 52 mm). La lesion periferica pleural izquierda mide 20 vs 22 mm y presenta escaso realce. Una imagen hipodensa perihiliar derecha ha aumentado de tamaño de 16 a 25 mm., no presenta realce. Derrame pleural bilateral loculado con componente intracisural. Corazón de tamaño conservado. Pericardio sin alteraciones. Vasos mediastínicos de calibre y trayecto conservado. Reservorio de quimioterapia en hemitórax derecho, con catéter venoso central subclavio ipsilateral, con extremo distal en aurícula derecha. Linfonodos mediastínicos de calibre conservado. Esqueleto torácico sin lesiones traumáticas ni sustitutivas. Fusión parcial de los arcos de las 6ª y 7ª costillas a izquierda.
Impresión: Control de sarcoma sinovial en tratamiento con múltiples lesiones nodulares pulmonares bilaterales de aspecto de implantes secundarios de menor cuantía, algunas de tamaño menor y otras tamaño similar que en examen previo. Tambien hay disminución de tamaño de lesión perihiliar izquierda y lesión pleural periferica izquierda. Una imagen perihiliar derecha aumentó de tamaño, pero la ausencia de realce plantea posible necrosis.